Informe de TC de tórax

Descripción de hallazgos:
Árbol traqueo-bronquial principal permeable. Pulmones poco insuflados. Enfisema paraseptal y centrolobulillar en ambos lóbulos superiores. Focos en vidrio esmerilado de ubicación central, algunos periféricos en ambos campos pulmonares, asociados a engrosamiento septal interlobulillar de predominio peribroncovascular. Nódulo de 3 mm en segmento lateral del lóbulo medio. Bandas atelectásicas subsegmentarias bilaterales, de predominio izquierdo. Mínimo derrame pleural derecho. No se observa derrame pericárdico. Corazón de tamaño aumentado. Con calcificaciones en ambas arterias coronarias. Grandes vasos mediastínicos de trayecto y calibre normales. Placas de ateroma calcificadas marginales en el cayado aórtico y aorta descendente y en tronco braquiocefálico derecho. No se observan linfonodos mediastínicos aumentados de tamaño. Columna torácica con marcada osteopenia y con cambios degenerativos. A nivel abdominal se identifica imagen nodular hipodensa de 40 mm adyacente al riñón derecho.

Impresión diagnóstica:
Signos de congestión pulmonar. Enfisema pulmonar. Nódulo del lóbulo medio de aspecto, indeterminado. Mínimo derrame pleural derecho. Cardiomegalia. Ateromatosis aórtica, tronco arterial braquiocefálico, y de coronarias.